TC de tórax
Hallazgos: Árbol tráqueo-bronquial principal permeable, con algunas secreciones en tráquea. Grandes vasos mediastínicos de trayecto y calibre normales. Sonda enteral con extremo infradiafragmático. Foco de condensación y atelectasia parcial del LII, de menor tamaño que en TC del 13/08/2014. Atelectasia subsegmentaria basal derecha. No se observan nódulos mayores de 3 mm. Derrame pleural laminar izquierdo. No se observan linfonodos mediastínicos aumentados de tamaño. Corazón de tamaño normal.
Impresión diagnóstica: Condensación y atelectasia parcial del LII, de menor tamaño que en examen previo. Derrame pleural laminar izquierdo.